Tomografía computada de tórax
Hallazgos: Vía aérea principal permeable. No se observan imágenes de condensación. Algunos nódulos pulmonares bilaterales menores de 4 mm que no han variado de tamaño respecto a examen previo. Imágenes quísticas pulmonares bilaterales de hasta 11mm, sin variaciones significativas. No se observa derrame pleural. Grandes vasos mediastínicos permeables y de calibre normal. Linfonodos mediastínicos menores de 10 mm. Linfonodos hiliares bilaterales de hasta 8 mm a izquierda, sin cambios. Corazón de tamaño normal.
Impresión: Pequeños nódulos pulmonares bilaterales estables en tamaño. Enfisema pulmonar leve.